TC de tórax
Hallazgos: Árbol traqueo-bronquial principal permeable. No se observan imágenes de condensación ni nódulos sospechosos. Discreto vidrio esmerilado en porción declive de ambos lóbulos inferiores, sugerente de hipoinsuflación. No se observa derrame pleural ni pericárdico. Imagen de densidad partes blandas en el mediastino anterior. Corazón de tamaño normal. Grandes vasos mediastínicos de trayecto y calibre normales. No se observan linfonodos mediastínicos aumentados de tamaño. Fractura conminuta del tercio medio de la clavícula izquierda. Depresión de las plataformas vertebrales superior e inferior de D7, sin un claro rasgo de fractura.
Impresión: Fractura conminuta de la clavícula izquierda. Depresión de las plataformas vertebrales de D7, no puede descartarse origen traumático. Imagen de partes blandas en el mediastino anterior, puede corresponder a hiperplasia tímica.